Informe de TC de tórax

Hallazgos:
Árbol traqueo bronquial principal permeable. Nódulos pulmonares sin cambios al comparar con examen anterior. Actualmente no se observan focos en vidrio esmerilado en comparación con examen previo. Algunas áreas de enfisema centro-lobulillar. No se observa derrame pleural ni neumotórax. Grandes vasos y corazón sin cambios. Linfonodos mediastínicos de leve mayor tamaño que lo habitual, sin variaciones al comparar con examen anterior. Fractura antigua del 5º arco costal derecho. Lesión esclerótica en segmento anterior del 6º arco costal izquierdo.

Impresión diagnóstica:
Regresión de las opacidades en vidrio esmerilado en comparación con examen de enero de 2014. Pequeños nódulos pulmonares estables.